TC de tórax
Hallazgos: Examen técnicamente adecuado, con buena opacificación de la arteria pulmonar y sus ramas. No se observan defectos de llene en el árbol arterial pulmonar compatibles con trombos. Tronco de la arteria pulmonar de 36 mm de diámetro. Cámaras cardiacas de tamaño conservado, con relación VD/VI = 1. Aorta elongada, de calibre conservado. Tenues placas de ateroma parcialmente calcificadas aorticas, coronarias No se observan linfonodos mediastínicos aumentados de tamaño. Superficies pleurales y pericardio sin alteraciones. Árbol traqueo-bronquial principal permeable, algunas secreciones a nivel del bronquio fuente derecho e impactación mucosa de la vía aérea distal para el lóbulo inferior. No se observan imágenes de condensación Persisten las imágenes nodulares descritas previamente sin cambios. No han aparecido otros nódulos pulmonares. No se observa derrame pleural ni neumotórax. Esqueleto torácico sin lesiones traumáticas ni infiltrativas. Pequeña hernia hiatal por deslizamiento
Impresión: Examen sin evidencias de tromboembolismo pulmonar actual. Dilatación del tronco de la arteria pulmonar que sugiere hipertensión pulmonar. Nódulos pulmonares sin cambios. Ateromatosis aorto-coronario. Pequeña hernia hiatal por deslizamiento